TOMOGRAFÍA COMPUTADA DE TÓRAX
HALLAZGOS: Árbol tráqueo-bronquial principal permeable. Pulmones bien insuflados, sin imágenes de condensación. Nódulos sólidos de 3 mm en segmento anterior del lóbulo superior derecho (imagen 95). Nódulos sólidos de 7 y 4 mm en el segmento basal lateral del lóbulo inferior derecho (imagen 189 y 195). Nódulos sólidos de 5 y 4 mm en los segmentos basales anteromedial y lateral del lóbulo inferior izquierdo (imagen 201 y 187). Todos estos nódulos permanecen sin cambios. No han aparecido otros nódulos. Atelectasia subsegmentaria lingular. Grandes vasos mediastínicos de trayecto y calibre normal. Superficies pleurales y pericardio sin alteraciones. No se observa derrame pleural. Corazón de tamaño normal. No se observaron adenopatías. Linfonodo calcificado axilar izquierdo. Nódulo vascularizado bien delimitado de 13 mm prevascular izquierdo, con densidad similar a la del lóbulo tiroideo derecho, puede corresponder a tejido tiroideo, el lóbulo tiroideo izquierdo es muy pequeño. No se observan lesiones óseas traumáticas ni destructivas. Imagen hipodensa bien delimitada de aspecto quístico de 11 mm en el segmento hepático IVa.
IMPRESIÓN DIAGNÓSTICA: Nódulos pulmonares bilaterales, de naturaleza indeterminada, sin cambios.